TC de tórax
Descripción de hallazgos: Árbol traqueo-bronquial principal permeable. No se observan imágenes de condensación. Pequeños nódulos pulmonares de 3 mm, en el segmentos basal anterior del lóbulo inferior derecho (imagen 159) y basal lateral del lóbulo inferior izquierdo (imagen 212). Nódulo de 4 mm en el lóbulo superior izquierdo (imagen 90). Superficies pleurales y pericardio sin alteraciones. Corazón de tamaño normal. Grandes vasos mediastínicos de trayecto y calibre normales. Ateromatosis aortocoronaria. No se observan linfonodos mediastínicos aumentados de tamaño. Esqueleto torácico sin lesiones traumáticas ni destructivas. Cambios degenerativos de la columna dorsal.
Impresión: Pequeños nódulos pulmonares inespecíficos. Ateromatosis aortocoronaria.